Descripción de hallazgos:
Árbol tráqueo-bronquial principal permeable. Se observa marcada disminución de tamaño de las adenopatías mediastínicas e hiliares y de los nódulos de distribución peri linfática. Solo persisten nódulos adosados a la cisura en el segmento superior del LII, de menor tamaño que en examen previo. Pulmones bien insuflados, sin focos de condensación. No se observa derrame pleural. Grandes vasos mediastínicos de trayecto y calibre normal. Corazón de tamaño normal.

Impresión:
Marcada disminución de tamaño de las adenopatías y de los nódulos perilinfáticos respecto a examen anterior.